TOMOGRAFÍA COMPUTADA DE TÓRAX
DESCRIPCIÓN DE HALLAZGOS: Se logra adecuado contraste a nivel de la arteria pulmonar y ramas segmentarias. No se observan defectos de llene sugerentes de trombos. Arteria pulmonar a nivel de la bifurcación de calibre aumentado, mide 31 mm. Cardiomegalia, con relación VD/VI mayor a 1. No se observa desviación del septum. Árbol tráqueo-bronquial principal permeable. Grandes vasos mediastínicos de trayecto y calibre normal. Ateromatosis aórtica y de arterias coronarias. Pulmones poco insuflados. Enfisema pulmonar de predominio centrolobulillar. En las regiones apicales se observan algunos tractos lineales fibrosos. Foco de condensación y atelectasia parcial del LII. Bandas atelectásicas de aspecto cicatricial en LID. Derrame pleural laminar izquierdo. No se observan linfonodos mediastínicos aumentados de tamaño. Calcificación de anillos traqueales. Sonda enteral con extremo infradiafragmático.
IMPRESIÓN: Examen sin evidencias de tromboembolismo pulmonar. Foco de condensación y atelectasia del LII. Enfisema pulmonar. Derrame pleural laminar izquierdo. Residuos fibrosos en lóbulos superiores e inferior derecho. Cardiomegalia. Aumento del diámetro de la arteria pulmonar que sugiere hipertensión. Ateromatosis aórtica y de arterias coronarias.